Descripción de hallazgos:
Vía aérea principal permeable. No se observan focos de condensación ni nódulos sospechosos. Tampoco se identifican elementos sugerentes de enfermedad intersticial. Superficies pleurales y pericardio sin alteraciones. Corazón de tamaño normal. Mínima cantidad de líquido pericárdico, sin cambios respecto a estudio previo. Calcificación en descendente anterior. Grandes vasos mediastínicos de calibre y trayecto normales. Algunas calcificaciones parietales aórticas y del tronco arterial braquiocefálico. Los linfonodos paracardiacos, paraesofágico inferior y axilares han disminuido de tamaño, dentro de límites normales. No se identifican lesiones óseas traumáticas ni destructivas. Litiasis renal derecha de 5 mm.

Impresión:
No se observan signos de enfermedad pulmonar intersticial. Ateromatosis aórtica y coronaria. Nefrolitiasis derecha.